TOMOGRAFÍA COMPUTADA DE TÓRAX
DESCRIPCIÓN DE HALLAZGOS: Árbol traqueobronquial permeable. Pulmones sin imágenes de condensación. Escasos nódulos centrolobulillares periféricos en vidrio esmerilado, menores de 3 mm.. Patrón de atenuación inhomogénea del parénquima pulmonar bilateral y enfisema centrolobulillar leve, algo mayor en lóbulo inferior derecho Superficie pleural y pericardio sin alteraciones. Vasos mediastínicos de calibre conservados. Como variante anatómica se observa una arteria subclavia derecha aberrante y ambas arterias carótidas que nacen de tronco carótideo común. Corazón de tamaño normal. No se observan linfonodos mediastínicos aumentadas de tamaño. Esqueleto torácico sin lesiones destructivas. Espondilosis dorsal.
IMPRESIÓN: Leve enfisema centrolobulillar y nódulos centrolobulillares periféricos, posiblemente en contexto del hábito tabáquico.